Descripción de hallazgos:
Árbol tráqueo-bronquial principal permeable. Engrosamiento nodular de aproximadamente 4 mm del tercio medio-distal de la pared traqueal que no se moviliza con la tos. Leve dilatación bronquial a nivel del lóbulo inferior derecho compatible con bronquiectasias cilíndricas basales. Grandes vasos mediastínicos de trayecto y calibre normales. Placas de ateroma calcificadas en arco aortico y aorta descendente. Pulmones bien insuflados, sin imágenes de condensación. Pequeño nódulo calcificado en el lóbulo superior izquierdo menor de 2 mm. No se observa derrame pleural. Aumento en número de linfonodos paratraqueales y paraórticos, menores de 10 mm. Corazón de tamaño normal.

Impresión:
Pequeño nódulo de la pared traqueal que se sugiere estudiar en forma dirigida. Bronquiectasias cilindricas basales derechas. Ateromatosis aórtica. Pequeño nódulo calcificado superior izquierdo compatible con granuloma.